Tomografía computada de tórax
Hallazgos: Examen técnicamente limitado por hipoinsuflación pulmonar y artefactos de movimiento. Árbol tráqueo-bronquial principal permeable. Atelectasias parciales de ambos lóbulos inferiores. Engrosamiento septal intersticial basal derecho, del intersticio peribroncovasular y engrosamiento cisural. Densidades en vidrio esmerilado bilaterales posiblemente por la hipoinsuflación pulmonar Quiste subpleural de 14 mm en el segmento apical del lòbulo superior izquierdo. Derrame pleural bilateral de leve-moderada cuantía, mayor a izquierda. No se observa linfonodos mediastínicos aumentados de tamaño. Cardiomegalia a expensas de camraras derechas y aurícula izquierda. Pericardio fino. Arteria pulmonar de calibre aumentado, con un diámetro de 38 mm. Acentuado reflujo de medio de contraste hacia vena cava inferior y venas suprahepáticas. Calcificaciones en pared aórtica y arterias coronarias. Catéter subclavio derecho con extremo distal en tronco arterial braquiocefálico ipsilateral. Edema difuso del tejido celular subcutáneo de la pared toráxica.
Impresión: Signos de edema intersticial pulmonar. Derrame pleural bilateral de leve-moderada cuantía. Signos de hipertension pulmonar y sobrecarga del VD. Atelectasia parcial de ambos lobulos inferiores. Cateter subclavio derecho en tronco arterial braquiocefálico.